Tomografía computada de tórax
Descripción de hallazgos: Examen técnicamente adecuado con opacificación de la arteria pulmonar y sus ramas óptimas. No se identifican defectos de llenes en el tronco ni en las ramas principales ni segmentarias de la arteria pulmonar sugerente de trombo. Corazón de tamaño normal. La relación VD/VI es menor de 1. Pericardio sin alteraciones. Persiste linfonodos mediastínicos hiliares aumentados de tamaño, sin cambios. Grandes vasos mediastínicos de calibre conservado. El tronco de la arteria pulmonar es de calibre normal, mide 26 mm. Los cambios fibróticos permanecen sin cambios. Ha aumentado las opacidades en vidrio esmerilado, predominantemente en regiones de fibrosis. No se identifica neumotórax ni derrame pleural. Tampoco se visualizan condensaciones. No se identifican lesiones óseas destructivas.
Impresión: Examen negativo para tromboembolismo pulmonar o signos de sobrecarga derecha. Enfermedad pulmonar intersticial fibrosa con leve aumento del vidrio esmerilado al comparar con examen anterior.